TC de tórax

Hallazgos:
Patrón de engrosamiento septal en ambos pulmones, más marcado a izquierda, asociado a patrón micronodular de distribución peri linfática. Adenopatías hiliares y mediastínicas bilaterales, las mayores de aproximadamente 15 a 16 mm de diámetro. Grandes vasos mediastínicos sin alteraciones. Distensión del esófago proximal, hasta el nivel de la carina. Hacia distal, las paredes del esófago

Impresión:
Cámaras cardiacas de tamaño normal. No se observa derrame pericardico. No se observa derrame pleural. IR: Los diagnósticos diferenciales principales del patrón septal nodular incluyen linfangitis carcinomatosa y desordenes linfoproliferativos . Engrosamiento de las paredes esofágicas.